Tomografía computada de tórax
Hallazgos: Vía aérea principal permeable. El nódulo sólido de 4 mm en el segmento superior del lóbulo inferior derecho (imagen 162) no presenta cambios. No se identifica el nódulo subsólido descrito en el segmento posterior de lóbulo superior derecho. Otros pequeños nódulos derechos menores de 3 mm, sin cambios. No han aparecido nuevos nódulos. Atelectasias subsegmentarias bibasales. No se observa focos de condensación. Superficies pleurales y pericárdica sin alteraciones. Pequeña calcificación pleural del lóbulo inferior izquierdo, inespecífica. Corazón de tamaño normal. Calcificaciones coronarias. Pequeño divertículo en la pared septal de la aurícula izquierda, de 16 x 5 mm. Grandes vasos mediastínicos de calibre y trayecto normales. Ateromatosis parcialmente calcificada de aorta y vasos supraaórticos, con una placa hipodensa en el segmento proximal de la arteria subclavia izquierda que determina una estenosis de aproximadamente un 30% del lumen, sin cambios. No se observa linfonodos mediastínicos aumentados de tamaño. Lesión focal mixta en el cuerpo de la escápula derecha de 8 mm, de comportamiento no agresivo, sin cambios. Hemangioma del cuerpo vertebral de L1. Secuelas de fracturas costales posteriores izquierdas. Acentuados cambios degenerativos en columna vertebral. Aumento tamaño de la glándula tiroides, con nódulos hipodensos bilaterales. Signos de esófago entero anastomosis, sin masas presentes.
Impresión diagnóstica: Pequeños nódulos pulmonares derechos, de naturaleza indeterminada, sin cambios. Ateromatosis parcialmente calcificada aórtica, coronaria y de vasos supraaórticos. Bocio nodular.